TC de tórax

Hallazgos:
Vía aérea principal permeable. No se observa imágenes de condensación. Fenómenos hipoventilatorios en lóbulos inferiores. No se observa derrame pleural ni neumotórax. Grandes vasos mediastínicos de trayecto y calibre normales, con algunas placas de ateroma parietales parcialmente calcificadas aórticas y en troncos supraaórticos. Corazón de tamaño normal. En la actualidad, no se observa linfonodos mediastínicos ni hiliares aumentados de tamaño. Reservorio de quimioterapia en pared torácica anterior derecha con catéter con extremo en vena cava superior. Hernia hiatal por deslizamiento.

Impresión:
Sin signos de recidiva de su enfermedad de base Hernia hiatal por deslizamiento. Ateromatosis cálcica aórtica y de troncos supraaórticos.